Hallazgos: Examen técnicamente adecuado, con opacificación apropiada de la arteria pulmonar y sus ramas. No se observan defectos de llenado en la circulación arterial pulmonar compatibles con trombos. Tronco de la arteria pulmonar mide 35 mm de diámetro, similar a estudio previo. Dilatación del VI. Relación VD/VI < 1. Ateromatosis coronaria y cambios postquirúrgicos de revascularización miocárdica. Dilatación de la aorta ascendente hasta 43 mm, sin cambios. Marcada elongación y severa ateromatosis mixta aórtica y supraórtica. Dilatación aneurismática del arco aórtico inmediatamente distal a la emergencia de la subclavia izquierda donde alcanza los 36 mm de diámetro asociada a saliente de perfil sacular y placa de ateroma mixta, sugerente de placa ulcerada. No se observa flap de disección, hematomas ni signos de sangrado activo. Tampoco dilatación de las arterias bronquiales. Catéter venoso epicutáneo derecho con extremo distal en unión cavo-atrial. Árbol traqueobronquial principal permeable. Dilatación bronquial difusa, mayor el lóbulos inferiores. Han aparecido nuevos focos en vidrio esmerilado periféricos en los segmentos superior, basal posterior y lateral del LII. Retracción de opacidades en vidrio esmerilado bilaterales, siendo reemplazados por focos de condensación parcheados peribroncovasculares y periféricos, algunos de morfología en banda subpleural y arcadas, que determinan leve distorsión de la arquitectura pulmonar. No se observa derrame pleural ni pericárdico. Adenopatía subaórtica de 12 mm. Adenopatías hiliares de menor tamaño. Algunos signos de daño hepático. Cicatrices y quistes renales. Colecistolitiasis. Esqueleto torácico sin lesiones agresivas.
Impresión: Aparición de nuevos focos de vidrio esmerilado en lóbulo inferior izquierdo, hallazgo que puede estar en contexto de hemorragia alveolar o nuevos focos neumónicos. Sin evidencia de tromboembolismo pulmonar. Severa enfermedad ateroesclerótica con dilatación aneurismática y placa ulcerada del arco aórtico, sin cambios. Progresión del compromiso parenquimatoso pulmonar, con predominio actual del componente condensante con algunas características imagenológicas descritas en neumonía en organización. Resto del estudio sin cambios significativos que consignar.